Antecedentes clínicos: Neoplasia recto. Metástasis hepáticas.
Descripción de hallazgos: Tráquea y bronquios permeables. No se observan focos de condensación. Pequeño nódulo de 3 mm en el segmento basal lateral derecho, de contorno bien delimitado (imagen 316). Banda atelectásica subsegmentaria en el lóbulo inferior derecho. Superficies pleurales normales. Aorta torácica y arteria pulmonar de calibre conservado. Corazón de tamaño normal. Leve cantidad de líquido pericárdico. No se observan adenopatías hiliares o mediastínicas. Linfonodos cervicales inferiores y axilares normales. Estructura ósea sin lesiones destructivas o infiltrativas.
Impresión: Examen sin hallazgos sugerentes de diseminación en el tórax.